Tomografía computada de tórax

Hallazgos:
Artefacto de movimiento respiratorio, que disminuye la calidad de la imagen. Vía aérea principal permeable. No se identifican imágenes de condensación ni nódulos pulmonares sospechosos. Opacidad poligonal adyacente a la cisura menor derecha, que puede corresponder a un linfonodo intrapulmonar. Superficies pleurales sin alteraciones. El tronco arteria pulmonar ha aumentado de calibre, mide 32 mm. Relación arteria pulmonar / aorta mayor de 1. Resto de los grandes vasos mediastínicos de calibre normal. También se aprecia un tenue patrón de atenuación en mosaico difuso. Leve aumento de tamaño de la aurícula derecha. Restantes cavidades cardíacas de calibre conservado, con relación VI/VD menor de 1. Leve reflujo del medio de contraste a venas suprahepáticas. Persiste mínimo derrame pericárdico. No se identifican linfonodos mediastínicos aumentados de tamaño. Linfonodos en receso costofrénico anterior derecho y otro pequeño retrocrural derecho de 5 mm, sin cambios. Esqueleto óseo torácico sin lesiones óseas de aspecto agresivo.

Impresión:
Examen sin evidencias de diseminación torácica de primario conocido. Mínimo derrame pericárdico sin cambios. Dilatación del tronco de la arteria pulmonar y auricular derecha, que pueden traducir hipertensión pulmonar. Asociados a estos hallazgos a un patrón de atenuación en mosaico, considerar dentro de las posibilidades tromboembolismo pulmonar crónico, lo cual puede ser mejor caracterizado con angio TAC de tórax.